Tomografía computada de tórax

Hallazgos:
Tráquea y árbol bronquial principal permeable. No se observa focos de consolidación. Nódulos pulmonares bilaterales de ubicación subpleural sin cambios. No se observa neumotórax ni derrame pleural. Grandes vasos mediastínicos de calibre y trayecto conservados, con placa de ateromas calcificadas en la aorta. Destaca una placa ulcerada de 11 mm de espesor. No se identifica linfonodos mediastínicos aumentados de tamaño. Nódulos escleróticos óseos sin cambios.

Impresión diagnóstica:
Nódulos pulmonares subpleurales de naturaleza indeterminada sin cambios. Nodulos costales y vertebrales sin cambios. Aorta ateromatosa, placa ulcerada del arco.